Hallazgos:
Árbol traqueobronquial principal permeable. No identifico focos de condensación ni nódulos pulmonares sospechosos. Superficies pleurales sin alteraciones. Corazón de tamaño normal. Mínimas calcificaciones en el plano valvular aórtico. Pericardio fino, sin derrame. Grandes vasos mediastínicos de calibre y trayecto conservado. Leves calcificaciones parietales aórticas. Linfonodos mediastínicos e hiliares de tamaño conservado. Esqueleto torácico sin lesiones agresivas evidentes. Espondilosis tóraco-lumbar con acuñamiento anterior del cuerpo vertebral de T5. Cambios degenerativos y calcificaciones periarticulares bilaterales en articulaciones glenohumerales. Pequeña hernia hiatal por deslizamiento. Nódulo suprarrenal izquierdo bien definido de 15 mm, con densidad menor a 10 UH, posiblemente un adenoma. Divertículos colónicos sin signos de complicación.

Impresión diagnóstica:
Leve ateromatosis cálcica aórtica. Cambios degenerativos en columna tóracolumbar y articulaciones glenohumerales. Nódulo suprarrenal izquierdo. Diverticulosis colónica.